Antecedentes: Adenocarcinoma en unión gastroesofágica. Empiema de mediastinitis. Sospecha de colección perianastomótica. Neumotórax derecho post instalación de un catéter venoso. Diarrea.
Descripción de hallazgos: Al comparar con estudio anterior ha disminuido al derrame pleural derecho y se observa mejor expansión pulmonar. Tubo de drenaje hacía anterior sin cambios de posición y otro ingresando por la pared lateral con extremo en la región superior hacia posterior. Neumotórax derecho tabicado en la región superior y en el espesor del derrame pleural, leve a moderado. El neumotórax de mayor volumen no tiene relación con el drenaje pleural. Persiste un moderado derrame pleural izquierdo sin signos de tabicación. Atelectasia pasiva del lóbulo inferior izquierdo asociado al derrame. Aorta torácica y arteria pulmonar sin cambios. Catéter venoso en vena cava superior. Leve cantidad líquido pericárdico. Tubo de drenaje mediastínico. No se observan colecciones en el mediastino. Estructura ósea sin lesiones. Persiste un aumento de atenuación de las partes blandas de la pared torácica de menor magnitud en el estudio anterior, sin colecciones.
Impresión: Disminución del derrame pleural derecho. Neumotórax derecho tabicado leve a moderado. Moderado derrame pleural izquierdo y atelectasia pasiva. Mínimo derrame pericárdico.